Tomografía computada de tórax

Hallazgos:
Árbol tráqueo-bronquial principal permeable. Pulmones adecuadamente insuflados, sin imágenes de condensación. Nódulo de 6 mm en vidrio esmerilado en el segmento basal posterior del LII, no visualizado en estudio previo (imagen 209). Persisten los dos nódulos sólidos de 4 y 3 mm en el segmento lateral del lóbulo medio, sin cambios respecto de estudio previo (imágenes 170 y 188 respectivamente). No han aparecido otros nódulos. Superficies pleurales y pericardio sin alteraciones. Corazón de tamaño normal. Grandes vasos mediastínicos de trayecto y calibre normales. Tronco de la arteria pulmonar de 21 mm de diámetro. Placas ateromatosas parcialmente calcificadas en aorta. No se observa linfonodos mediastínicos aumentados de tamaño. Esqueleto torácico sin lesiones destructivas evidentes Pequeña hernia hiatal por deslizamiento.

Impresión:
Nódulos pulmonares sólidos derechos y pequeño nódulo subsólido izquierdo, de naturaleza indeterminada. Ateromatosis aórtica. Hernia hiatal.